Informe de TC de tórax

Hallazgos:
Árbol traqueo-bronquial principal permeable. Pulmones adecuadamente insuflados. No se observa focos de condensación ni nódulos. En particular, se ha resuelto la opacidad nodular del lóbulo superior izquierdo. Leve enfisema paraseptal. Contornos pleurales y pericardicos sin alteraciones. Grandes vasos mediastínicos de calibre y trayectos conservados. Placas de ateroma calcificadas parietales aórticas. Corazón de tamaño normal. Calcificaciones coronarias. No se observa linfonodos mediastínicos aumentados de tamaño. No se identifica lesiones traumáticas ni infiltrativas en esqueleto torácico.

Impresión:
Se ha resuelto el nódulo pulmonar del lóbulo superior izquierdo. Ateromatosis aortocoronaria.